TC de tórax
Hallazgos: Examen técnicamente adecuado, con buena opacificación de la arteria pulmonar y sus ramas. No se observan defectos de llene en el árbol arterial pulmonar compatibles con trombos. Tronco de la arteria pulmonar de 27 mm de diámetro. Relación VD/VI < 1. Ambos valores en rango normal. Grandes vasos mediastínicos sin alteraciones. Calcificaciones parietales aórticas y en troncos supraaórticos. No se observan linfonodos mediastínicos aumentados de tamaño. Corazón de tamaño normal. Superficies pleurales y pericardio sin alteraciones. Árbol traqueo-bronquial principal permeable. Pulmones adecuadamente insuflados. Opacidad en lóbulo superior izquierdo correspondiente a condensación visualizada en estudio previo, actualmente de menor tamaño respecto a ese examen, presenta características de atelectasia principalmente. Pequeña hernia hiatal por deslizamiento. Esqueleto torácico sin lesiones.
Impresión: Opacidad en LSI, de menor tamaño que en estudio previo. Ateromatosis calcica aórtica y troncos supraaórticos.